TOMOGRAFÍA COMPUTADA DE TÓRAX

HALLAZGOS:
Árbol traqueo-bronquial principal permeable. Masa pulmonar del segmento superior del lóbulo inferior izquierdo, actualmente a disminuido de tamaño, mide 2.6 x 2.8 cm, con centro cavitado. Pequeño nódulo pulmonar de 3 mm en segmento apicoposterior del lóbulo superior izquierdo de aspecto benigno. Se observa disminución de tamaño de adenopatías mediastínicas e hiliares, con respecto a examen anterior. Adenopatía infracarinal de 2 x 3.8 cm (antes 2 x 5 cm), adyacente a bronquio izquierdo de 1.83 cm (antes 2.1 cm), las restantes adenopatías observadas miden menos de 1 cm. Grandes vasos mediastínicos de trayecto y calibre normales. Corazón de tamaño normal. Esqueleto torácico sin lesiones. Hernia hiatal por deslizamiento, contiene un pequeño segmento del fondo gástrico. Reservorio de quimioterapia en tórax derecho, con borde inferior en vena cava superior.

IMPRESIÓN:
Masa pulmonar cavitada izquierda de menor tamaño con respecto a examen previo. Adenopatías mediastínicas e hiliares de menor tamaño que en examen previo.